Hallazgos: Árbol tráqueo-bronquial principal de calibre normal. Opacidades en vidrio esmerilado y reticulares, asociadas a bronquiectasias por tracción de predominio subpleural y basal, más acentuadas a izquierda, no muestran cambios significativos. No se observa derrame pleural ni neumotórax. No se observa linfonodos mediastínicos aumentados de tamaño. Grandes vasos mediastínicos de trayecto y calibre normal. Corazón de tamaño normal. Aparece pequeño bolsillo de derrame pericárdico a derecha. Pequeña hernia hiatal por deslizamiento.
Impresión: Enfermedad pulmonar intersticial fibrosa secundaria a colagenopatía con patrón de posible UIP, sin cambios significativos. Pequeño derrame pericárdico. Pequeña hernia hiatal por deslizamiento.